TC de tórax

Hallazgos:
Vía aérea central permeable. No se observan imágenes de condensación. Se identifican dos nódulos pulmonares, uno de 6 mm. en vidrio esmerilado en el lóbulo superior izquierdo (imagen 89) y otro nódulo sólido poligonal de 4 mm. basal izquierdo (imagen 168). No se observa derrame pleural. Corazón de tamaño normal. No se observa derrame pericárdico. Vasos mediastínicos de trayecto y calibre normales. No se observan linfonodos mediastínicos aumentado de tamaño.

Impresión:
Nódulo pulmonar sólido en lóbulo inferior izquierdo poligonal con aspecto de linfonodo intrapulmonar. Nódulo pulmonar en vidrio esmerilado del lóbulo superior izquierdo que se sugiere controlar.